Antecedentes clínicos:
Insuficiencia hepática.

Hallazgos:
TRaquea y bronquios permeables, de calibre normal. Ascenso del hemidiafragma derecho. Atelectasia en ambos lóbulos inferiores y LM. Leve derrame pleural izquierdo, sin evidencias de engrosamiento pleural o tabicación. No se observan nódulos pulmonares sospechosos. Garndes vasos del mediastino de trayecto y calibre conservado. Corazón de tamaño normal. No se observan adenopatías hiliares o mediastínicas. Ascitis. No se identifican lesiones óseas.

Impresión diagnóstica:
Derrame pleural izquierdo leve. Atelectasia basal bilateral mayor a derecha.